Informe de TC de tórax
Hallazgos: Examen limitado por artefacto de movimiento. Adecuado contraste de arteria pulmonar y ramas segmentarias. No se observan defectos de llene sugerentes de trombos. Arteria pulmonar de calibre normal, mide 23 mm en el tronco. Corazón aumentado de tamaño, con crecimiento de las aurículas, sin desviación de septo y con relación VD/VI menor a 1. Aorta de calibre normal, con placas de ateroma parietales calcificadas y en troncos supraaórticos. Linfonodos mediastínicos e hiliares levemente aumentados de tamaño. Árbol tráqueo-bronquial principal permeable. Engrosamiento del intersticio axial bilateral. Pulmones hipoinsuflados. Ascenso del hemidiafragma izquierdo y hernias diafragmáticas posteriores izquierdas con contenido adiposo. No se observa focos de condensación. Algunos nódulos pulmonares derechos menores de 3 mm. Áreas parenquimatosas de menor densidad que pueden corresponder a atrapamiento aéreo. Enfisema paraseptal y centrolobulillar pulmonar bilateral, de predominio en lóbulos superiores. Leve derrame pleural bilateral. No se observa neumotórax. Fracturas antiguas de arcos costales posteriores izquierdos.
Impresión: Examen sin evidencias de tromboembolismo pulmonar. Leve derrame pleural bilateral. Algunos signos de edema intersticial. Enfisema pulmonar. Cardiomegalia, con crecimiento biauricular.